Informe de TC de tórax

Hallazgos:
Árbol traqueo bronquial permeable. Grandes vasos mediastínicos de calibre y trayecto conservado. Se observan múltiples nódulos pulmonares: de 8 mm en segmento posterior del lóbulo inferior izquierdo (imagen 140), de 7.5 mm cavitado en segmento superior del lóbulo inferior derecho (imagen 89) que han permanecido estables. Nódulo de 7 mm en LII que en previo media 3 mm (img 101). Nódulo de 7 mm en LSD que en previo media 3 mm (img 40). Nódulos de 5 mm en campo derecho previamente no visibles (img 92, 67). Múltiples otros nódulos de menor tamaño bilaterales. Bandas atelectásicas en segmentos lingulares. No se observa imágenes de condensación ni derrame pleural. No se visualiza neumotórax. Sin presencia de adenopatías mediastínicas. Corazón de tamaño normal. No se visualizan lesiones óseas toráxicos traumáticas ni destructivas.

Impresión:
Control de neoplasia que muestra nódulos pulmonares, algunos han aumentado de tamaño y han aparecido nuevos en relación a examen anterior.